INFORME DE TC DE TÓRAX

DESCRIPCIÓN DE HALLAZGOS:
Pulmones hipoinsuflados y artefacto de movimiento que limita la evaluación, en este contexto: Árbol traqueobronquial principal permeable. Quiste pulmonar de 6 mm en el segmento basal posterior del lóbulo inferior izquierdo. No se observan signos de condensación ni nódulos sospechosos. Derrame pleural laminar izquierdo, asociado a atelectasias subsegmentarias basales ipsilaterales. Pericardio fino, leve derrame pericárdico. Corazón aumentado de tamaño, calcificación del arco aórtico. Grandes vasos mediastínicos de calibre y trayecto conservados, ateromatosis del arco aórtico y aorta descendente. Gran adenopatía paraaórtica de 24 mm de eje menor, otra de 10 mm hiliar derecha y en la cadena mamaria interna derecha. Esqueleto torácico sin rasgo de fractura ni lesión ósea destructiva.

IMPRESIÓN DIAGNÓSTICA:
Leve derrame pericárdico. Cardiomegalia. Adenopatías mediastínicas y de la cadena mamaria interna derecha. Derrame pleural laminar izquierdo, asociado a atelectasias subsegmentarias. Quiste pulmonar. Ateromatosis aórtica. Examen técnicamente limitado.